TOMOGRAFÍA COMPUTADA DE TÓRAX

HALLAZGOS:
Vía aérea principal permeable. Ascenso del hemidiafragma izquierdo. No se observa focos de condensación. Nódulo pulmonar sólido de 9 mm en segmento anterior del lóbulo superior derecho. Pequeños nódulos de 2 mm paracisurales derechos. Imagen quística de 8 mm ene el lóbulo superior izquierdo. No se observa derrame pleural ni neumotórax. Grandes vasos mediastínicos de calibre conservado, con placas de ateroma parcialmente calcificadas parietales aórticas, en troncos supraaórticos y arteria vertebral izquierda. Corazón de tamaño normal. Calcificaciones en arterias coronarias. Finas calcificaciones en válvula aórtica. Pequeño flap de disección en el origen del tronco celíaco. Linfonodos mediastínicos de tamaño normal, algunos calcificados. Nódulos tiroideos izquierdos hipodensos de hasta 9 mm. La 8va costilla izquierda se observa bífida en su tercio medio, asociada a adelgazamiento de los planos musculares suprayacentes y a trayecto lineal de aspecto cicatricial que alcanza el plano cutáneo, hallazgos que posiblemente sean de origen secuelar.

IMPRESIÓN DIAGNÓSTICA:
Nódulos pulmonares derechos de naturaleza indeterminada. Ateromatosis cálcica aórtica, de troncos supraaórticos y arterias coronarias. Flap de disección del tronco celíaco.